Tomografía computada de tórax

Descripción de hallazgos:
Árbol traqueo-bronquial principal permeable. Leve engrosamiento bronquial bilateral. Pulmones adecuadamente insuflados, sin imágenes de condensación. Leve enfisema pulmonar sub pleural superior bilateral. Se observan dos nódulos en el segmento basal anterior del LID el mayor mide 6 mm y el menor 5 mm de diámetro mayor, de aspecto indeterminado. (imágenes 89 y 90) Superficies pleurales y pericardio sin alteraciones. Corazón de tamaño normal. Grandes vasos mediastínicos de trayecto y calibre normales. No se observan linfonodos mediastínicos aumentados de tamaño. Esqueleto torácico sin lesiones traumáticas ni infiltrativas evidentes.

Impresión:
Enfisema pulmonar. Pequeños nódulos pulmonares derechos de aspecto indeterminado.